Tomografía computada de tórax

Hallazgos:
Vía aérea principal permeable. Engrosamiento difuso de las paredes bronquiales segmentarias y subsegmentarias, que determina disminución de calibre y el lumen. La tráquea y bronquios principales presentan calibre y grosor parietal normales, sin alteraciones del tejido adiposo circundante. No se observa focos de condensación ni nódulos de carácter sospechoso. Tenues opacidades en vidrio esmerilado parcheadas en el lóbulo inferior derecho, inespecíficas, pudieran ser hipoventilatorias. Quiste aéreo de pared fina en el lóbulo inferior derecho de 15 mm, inespecífico. Grandes vasos mediastínicos permeables y de calibre normal. No se observan cambios inflamatorios perivasculares. Orígenes de los troncos supraaórticos permeables y de calibre normal, así como el origen del tronco celíaco, arteria mesentérica superior y arterias renales. Calcificaciones parietales pequeñas en aorta descendente. Corazón de tamaño normal, no se observa derrame pericárdico. No se observa adenopatías ni lesiones óseas destructivas. Pequeño quiste de aspecto simple cortical renal derecho.

Impresión diagnóstica:
Engrosamiento difuso de las paredes bronquiales segmentarias y subsegmentarias, inespecífico.